TOMOGRAFÍA COMPUTADA DE TÓRAX
HALLAZGOS: Árbol tráqueo-bronquial principal permeable. Moderado derrame pleural bilateral asociado a pequeñas atelectasias pasivas de segmentos basales Cardiomegalia. Aumento del diámetro del tronco de la arteria pulmonar, que mide hasta 33 mm de diámetro. Aorta y vena cava de trayecto y calibre normal. Extensa ateromatosis cálcica de la aorta ascendente, arco, aorta descendente, tronco arterial braquiocefálico y carótida común izquierda. También de arteria coronaria izquierda, principalmente descendente anterior. No se observa linfonodos mediastínicos aumentados de tamaño. Pequeño foco de densidades irregulares de aspecto residual en el segmento apicoposterior del lobulo superior izquierdo.
IMPRESIÓN: Ateromatosis calcica de la aorta, ramas principales y arteria coronaria izquierda. Moderado derrame pleural y atelectasias pasivas bilaterales. Cardiomegalia. Leve dilatación del tronco de la arteria pulmonar, lo que puede constituir un signo de hipertensión pulmonar secundaria.